TC de tórax

Hallazgos:
Examen técnicamente limitado por artefactos de movimiento, lo que degenera la calidad de imagen. Árbol traqueo-bronquial principal permeable. Pulmones poco insuflados, no se observa imágenes de condensación ni nódulos sospechosos. Atelectasias subsegmentarias basales. Superficies pleurales y pericardio sin alteraciones. Corazón de tamaño normal. Ateromatosis coronaria. Grandes vasos mediastínicos de trayecto y calibre normales. Ateromatosis marginal aórtica. No se observan linfonodos mediastínicos aumentados de tamaño. Esqueleto torácico sin lesiones traumáticas ni infiltrativas evidentes. Espondilosis dorsal alta.

Impresión:
Atelectasias subsegmentarias basales Ateromatosis aórtica y coronaria.